TC de tórax
Hallazgos: Vía aérea principal permeable. Moderado derrame pleural derecho, con densidad líquido. Mínimo engrosamiento pleural liso derecho. Catéter tipo pigtail con extremo distal en la región basal del espacio pleural a derecha. No se observa derrame pleural izquierdo. Atelectasias subsegmentarias basales izquierdas y atelectasias de morfología redondeada en el pulmón derecho. No se observa nódulos sospechosos. Grandes vasos mediastínicos de calibre normal, permeables. No se observa linfonodos mediastínicos mayores de 10 mm. Corazón de tamaño normal. Leve derrame pericárdico. Esqueleto torácico sin lesiones destructivas. Pequeños quistes de aspecto simple renales izquierdos.
Impresión: Moderado derrame pleural derecha. Leve derrame pericárdico. Atelectasias bilaterales.